TC de tórax
Hallazgos: Árbol traqueo-bronquial principal permeable. Pulmones adecuadamente insuflados, sin imágenes de condensación. Nódulo pulmonar calcificado en el segmento medial del lóbulo medio, mide 9 mm, sin cambios respecto a estudio previo. No se observan otros nódulos pulmonares. Superficies pleurales y pericardio sin alteraciones. Corazón de tamaño normal. Grandes vasos mediastínicos de trayecto y calibre normales. Ateromatosis cálcica aórtica. No se observan linfonodos mediastínicos aumentados de tamaño. No se observan lesiones óseas infiltrativas. Cambios degenerativos de la columna dorsal. Nódulo subcutáneo ubicado en pared torácica anterior izquierda, mide 12 x 15 mm, sin cambios respecto a estudio previo. Reservorio de quimioterapia en región torácica derecha antero-superior, con extremo distal del catéter en vena cava superior.
Impresión diagnóstica: Examen sin evidencias de diseminación intratorácica de primario conocido. Ateromatosis aórtica.